Informe de TC de tórax
Hallazgos: Arteria pulmonar adecuadamente contrastada, aumentada de calibre, mide 3,4 cm. No se observan defectos de llene sugerentes de tromboembolismo pulmonar. Aorta permeable con placas de ateroma calcificadas en su pared, de calibre conservado. Corazón de tamaño normal, con hipertrofia de paredes ventriculares izquierdas. Relación VD-VI menor de 1. Calcificaciones en relación a válvula mitral. Calcificaciones en trayecto de arterias coronarias. Tráquea y bronquios principales permeables. Se observan linfonodos mediastínicos, los de mayor tamaño paraitraqueales superiores, prevasculares, periesofagicos e hiliares derechos, que miden hasta 14 mm de diámetro mayor. Derrame pericárdico laminar. Disminución de volumen pulmonar, en ambos pulmones se observan áreas de vidrio esmerilado parcheadas que comprometen todos los lobulos, de predominio bibasal asociados a engrosamiento septal, retículo-intralobulillar y bronquiectasias por tracción en ambas bases. No se observa panalización. Bula aislada de 2.7 cm en el lóbulo superior derecho. No se observa condensación, neumotórax ni derrame pleural. Incidentalmente en los cortes abdominales se observan calculos calcificados en vesicula biliar.
Impresión diagnóstica: Examen negativo para tromboembolismo pulmonar. Enfermedad pulmonar intersticial difusa con elementos de fibrosis, sus características orientan a UIP o NSIP fibrosa. Signos de hipertensión pulmonar. Ateromatosis cálcica aórtica y coronaria. Colelitiasis.